Informe de TC de tórax

Hallazgos:
Vía aérea principal permeable. Los nódulos pulmonares bilaterales no presenta cambios. No se observa derrame pleural. Grandes vasos mediastínicos de trayecto y calibre normales. Placa ateromatosa en arteria subclavia izquierda sin provocar estenosis significativa. Corazón de tamaño normal. Catéter de quimioterapia con su extremo distal en vena cava superior. No se observa linfonodos mediastínicos aumentados de tamaño. Bocio. Nódulos tiroideos. No se observan lesiones óseas.

Impresión:
Nódulos pulmonares estables.